TOMOGRAFÍA COMPUTADA DE TÓRAX

HALLAZGOS:
Vía aérea central permeable. No observo imágenes de condensación ni nódulos mayores de 4 mm. Derrame pleural bilateral de mayor cuantía a derecha, asociado a atelectasias pasivas bilaterales. Neumotórax de leve cuantía ubicado en el aspecto anterior del hemitórax derecho. Pericardio sin alteraciones. Corazón de tamaño normal. Tronco de la arteria pulmonar mide 30 mm. Resto de los grandes vasos mediastínicos de trayecto y calibre normales. No observo linfonodos mediastínicos aumentados de tamaño. Ateromatosis aórtica y de vasos supraaórticos. Catéter venoso central con extremo distal en vena braquiocefálica derecha. Esqueleto torácico sin lesiones destructivas evidentes.

IMPRESIÓN DIAGNÓSTICA:
Neumotórax leve a derecha. Derrame pleural bilateral de mayor cuantía a derecha, asociado a atelectasia pasiva. Leve dilatación del tronco de la arteria pulmonar. Ateromatosis aórtica y vasos supraaórticos.